TOMOGRAFÍA COMPUTADA DE TÓRAX
DESCRIPCIÓN DE HALLAZGOS: Árbol traqueo-bronquial principal permeable. Persiste el patrón nodular de distribución perilinfática y al azar, asociado a algunas imágenes de árbol en brote. Disminución del foco de condensación segmentos basales del lóbulo inferior derecho, donde actualmente predominan opacidades en vidrio esmerilado. Persiste el leve derrame pleural a derecha, con desaparición del derrame izquierdo. Superficies pleurales y pericardio sin alteraciones. Corazón de tamaño normal. Grandes vasos mediastínicos de trayecto normales. Adenopatías paratraqueales superior derecha, subcarinales e hiliares bilaterales, sin variaciones significativas. Linfonodo axilar derecho y paracardíaco de 14 y 6 mm sin cambios. Esqueleto torácico sin lesiones traumáticas ni infiltrativas evidentes.
IMPRESIÓN: Múltiples nódulos pulmonares bilaterales de distribución al azar y perilinfática, sugerente de tuberculosis miliar. Adenopatías hiliares y mediastínicas sin variaciones significativas. Disminución de la condensación basal derecha, con opacidad en vidrio esmerilado en esta zona. Leve derrame pleural a derecha y regresión a izquierda